HALLAZGOS: Árbol tráqueo-bronquial principal permeable. Grandes vasos mediastínicos de trayecto y calibre normal. Calcificaciones aórticas y coronarias. Derrame pleural moderado a severo izquierdo con componente subpulmonar. Atelectasia de lóbulo inferior izquierdo. No se observa linfonodos mediastínicos aumentados de tamaño. Corazón de tamaño normal. Suturas esternales continuas. Puentes aortocoronarios. Colección liquida laminar retroestenal. Cables de desfibrilación en mediastino anterior.
IMPRESIÓN DIAGNÓSTICA: Derrame pleural moderado a severo, atelectasia de LII. Cambios postquirurgicos en mediastino.